Descripción de hallazgos:
Árbol traqueo-bronquial principal permeable. Secreciones traqueales y algunas imágenes de impactación mucosa. Leve engrosamiento traqueo-bronquial, más significativos hacia el pulmón izquierdo donde se identifican numerosas opacidades nodulares centrolobulillares en vidrio esmerilado, con algunos de ellos de configuración en "árbol en brote" y que comprometen principalmente la língula y lóbulo inferior izquierdo. No se observan focos de condensación. Superficies pleurales y pericardio sin alteraciones. Grandes vasos mediastínicos de calibre y trayecto conservados. Placas ateromatosas calcificadas aórticas y en arteria subclavia izquierda. Corazón de tamaño normal, Calcificaciones coronarias y stent en descendente anterior. No se identifican linfonodos mediastínicos mayores de 10 mm. No se observan lesiones óseas infiltrativas ni destructivas evidentes.

Impresión diagnóstica:
Signos de bronquiolitis infecciosa en territorios descritos del pulmón izquierdo. Ateromatosis aortocoronaria y de vasos supraaórticos.